DESCRIPCIÓN DE HALLAZGOS:
Árbol traqueo-bronquial principal permeable. No se observan focos de condensación ni nódulos mayores de 3 mm. Fina banda atelectásica basal derecha. Fino retículo cortical de predominio en língula y segmentos anteriores de ambos lóbulos inferiores, inespecífico. No se observa derrame pleural. Corazón de tamaño normal. No se observa derrame pericárdico. Grandes vasos mediastínicos de trayecto y calibre habituales. Pequeñas placas de ateroma calcificadas a nivel del arco y aorta descendente. No se identifican adenopatías mediastínicas ni hiliares. No se observa lesiones óseas traumáticas ni destructivas. HALLAZGOS: Examen sin evidencia de diseminación torácica de primario conocido. Tenue retículo cortical de predominio en língula y lóbulos inferiores, inespecífico. Ateromatosis aórtica.